Tomografía computada de tórax

Hallazgos:
Tráquea y bronquios de calibre normal, permeables. Enfisema pulmonar focal paraseptal en el lóbulo superior derecho, sin cambios. No se observa áreas de condensación. Persiste sin cambios pequeño nódulo sólido periférico de 5 mm en el segmento apical del lóbulo superior derecho (imagen 47). Pequeño nódulo calcificado basal derecho, benigno. Superficies pleurales lisas, no se observa derrame. Corazón de tamaño normal. Arteria pulmonar de calibre normal. Aorta de calibre y trayecto normales, con pequeñas placas de ateroma parcialmente calcificadas en las paredes. No se identifican adenopatías mediastínicas ni axilares. No se identifica lesiones óseas destructivas.

Impresión diagnóstica:
Pequeño nódulo pulmonar derecho sin cambios. Enfisema pulmonar. Ateromatosis aórtica.